TOMOGRAFÍA COMPUTADA DE TÓRAX

HALLAZGOS:
Examen técnicamente adecuado, con buena opacificación de la arteria pulmonar y sus ramas. No se observan defectos de llene en el árbol arterial pulmonar compatibles con trombos. Tronco de la arteria pulmonar de 37 mm de diámetro. Relación VD/VI mayor a 1. Grandes vasos mediastínicos sin alteraciones. No se observa dilatación de arterias bronquiales No se observan linfonodos mediastínicos aumentados de tamaño. Corazón aumentado de tamaño. Superficies pleurales y pericardio sin alteraciones. Árbol traqueo-bronquial principal permeable. Pulmones hipoinsuflados, sin imágenes de condensación ni nódulos. Patrón en mosaico de perfusión de predominio apical bilateral. Signos sugerentes de daño hepático. Ascitis perihepática y periesplénica Esqueleto torácico sin lesiones.

IMPRESIÓN DIAGNÓSTICA:
Examen sin evidencias de tromboembolismo pulmonar agudo. Signos sugerentes de daño hepático. Signos de hipertensión pulmonar con sobrecarga de VD ¿TEP crónico? ¿Sd. Hepatopulmonar?